Hallazgos: Árbol traqueobronquial principal permeable. No se observan focos de condensación, derrame pleural ni neumotórax. Algunos nódulos pulmonares y subpleurales bilaterales de hasta 4 mm, que no muestran variaciones significativas de tamaño. Banda atelectásica del lóbulo medio. Grandes vasos mediastínicos de calibre y trayecto normales. Corazón de tamaño normal. Linfonodos mediastínicos de tamaño normal. Nódulo hipodenso tiroideo izquierdo de 6 mm.
Impresión diagnóstica: Pequeños nódulos pulmonares de naturaleza indeterminada, sin cambios.